Hallazgos: Vía aérea principal permeable. Cambios postquirúrgicos en relación al lóbulo medio. Pequeño quiste enfisematoso en el lóbulo inferior izquierdo hígado. No se identifican focos de condensación. No se observa derrame ni engrosamientos pleurales. Corazón de tamaño normal. Grandes vasos del mediastino sin alteraciones, de calibre normal. No se observan adenopatías mediastínicas. Esqueleto torácico sin alteraciones.
Impresión diagnóstica: Examen sin hallazgos significativos.